HALLAZGOS: Suturas de esternotomía en línea media. Prótesis valvular aórtica. Grandes vasos mediastínicos de trayecto y calibre normal. Ateromatosis cálcica de aorta. Extenso derrame pleural derecho, con posible engrosamiento pleural nodular, asociado a condensación de aspecto atelectásico del lóbulo inferior derecho. No se observa focos de condensación en el lóbulo del pulmón izquierdo. Nódulos pulmonares de 7 mm en el segmento medial del lóbulo medio y en el segmento lateral del lóbulo inferior izquierdo. Nódulo pulmonar de 4 mm. en el segmento lateral del LM. No se observa derrame pleural a izquierda. No se observa linfonodos mediastínicos aumentados de tamaño. Corazón de tamaño normal. En ventana ósea se observa fracturas de los cuerpos vertebrales T10-T12, L1-L2, compatibles con diagnósticos de referencia.
IMPRESIÓN: Extenso derrame pleural derecho, con posible engrosamiento pleural nodular que se sugiere caracterizar con tomografía con medio de contraste. Nódulos pulmonares de características indeterminadas. Múltiples fracturas vertebrales dorsolumbares de aspecto infiltrativo, en relación con su diagnóstico de referencia.